TC de tórax
Hallazgos: Árbol traqueo-bronquial principal permeable. Atelectasia subsegmentaria basal posterior izquierda, sin cambios. No se observan imágenes de condensación. Nódulos pulmonares bilaterales conocidos, sin variaciones significativas de tamaño. No han aparecido nuevos nódulos sospechosos. Superficies pleurales y pericardio sin alteraciones. Corazón de tamaño normal. Grandes vasos mediastínicos de trayecto y calibre normales. Leve ateromatosis aórtica calcificada. No se observan linfonodos mediastínicos aumentados de tamaño. Pequeño linfonodo de 4 mm en la cadena mamaria derecha, sin cambios. Esqueleto torácico sin lesiones traumáticas ni infiltrativas. Cambio degenerativo de la columna dorsal.
Impresión: Control de cáncer de ovario, sin evidencia de diseminación torácica. Nódulos pulmonares bilaterales, de aspecto específico, sin cambios. Atelectasia subsegmentaria basal izquierda, sin cambios. Ateromatosis aórtica calcificada.